TC de tórax

Hallazgos:
Tráquea y bronquios principales permeables. Leve engrosamiento de paredes bronquiales en los lóbulos inferiores. No se observan focos de condensación pulmonar. Leve derrame pleural bilateral con densidad homogénea, sin signos de loculación. Atelectasia pasiva en el parénquima pulmonar adyacente, mayor a izquierda. Grandes vasos mediastínicos de trayecto calibre normales. Ateromatosis calcificada aórtica y de vasos supraaórticos. Vía venosa en tronco venoso braquiocefálico izquierdo. Desde la región retrofaríngea se observa una colección 13 cm de longitud que se dirige hacia caudal por detrás del esófago y se extiende inferior a la región subcarinal hasta la altura de T8. Presenta un lóculo lateral derecho en tercio medio de 25 mm y otros dos lóculos inferiores. Con uso de contraste presenta captación periférica del contorno, con algunas zonas de contornos menos definidos. Aumento de densidad del tejido adiposo del mediastino adyacente. La pared del esófago se observa parcialmente definida, sin signos sugerentes de rotura. No hay evidencia de gas en el mediastino. El catéter de drenaje cervical presenta su extremo en el mediastino anterior adyacente a tronco arterial braquiocefálico. No se observan colecciones a este nivel. Linfonodos mediastínicos de tamaño normal. Corazón aumentado de tamaño. Sonda enteral avanzada al abdomen.

Impresión:
Colección mediastínica retroesofágica parcialmente delimitada que alcanza hasta la altura del cuerpo vertebral de T8. Leve derrame pleural bilateral sin signos de loculación.